Descripción de hallazgos: Árbol traqueo-bronquial principal permeable. Tubo traqueal a 24 mm de la carina. Pequeñas imágenes aéreas adyacentes al bronquio fuente izquierdo que pudiesen corresponder a broncoceles. Secreciones en algunos bronquios segmentarios basales de ambos lóbulos inferiores. Focos de condensación - atelectasia de los segmentos basales de ambos lóbulos inferiores. Nódulo sólido de 6 mm en el segmento medial del lóbulo medio y otro de 3 mm apical derecho. Superficies pleurales sin alteraciones. No se observa derrame pleural. Corazón de tamaño aumentado. Grandes vasos mediastínicos de calibre normal. Placas de ateroma calcificadas del arco aórtico y porción descendente. Arterias carótidas comunes tortuosas. No se observan linfonodos mediastínicos aumentados de tamaño. No se observan lesiones óseas de aspecto infiltrativo. Fracturas costales antiguas bilaterales. Tiroides de aspecto heterogéneo. Lesión renal izquierda de 5,8 cm, que posiblemente corresponde a un quiste. Nódulo suprarrenal derecho de 1,2 cm, con densidad menor de 10 UH que impresiona corresponder a un adenoma suprarrenal. Catéter venoso yugular derecho, con extremo distal insinuado en aurícula derecha. Sonda enteral avanzada hasta estómago.
Impresión diagnóstica: Focos de condensación- atelectasias en ambos lóbulos inferiores, hallazgo que puede ser mejor caracterizado con uso de contraste. Nódulos pulmonares derechos, inespecíficos. Cardiomegalia. Ateromatosis aórtica.